Informe de TC de tórax
Hallazgos: Tráquea y bronquios principales permeables, de calibre normal. Derrame pleural izquierdo de leve mayor cuantía que en el estudio previo del 11 de septiembre con moderado engrosamiento pleural de contorno liso sugerente de cambios inflamatorios y signos de edema del tejido adiposo extrapleural. Condensación en el lóbulo inferior izquierdo asociado al derrame. Edema intersticial en el lóbulo superior izquierdo posiblemente secundario al derrame. Bandas atelectásicas en el língula. Grandes vasos y corazón sin cambios. Linfonodos mediastínicos, hiliares y parietales normales.